Descripción de hallazgos:
En el territorio vascular pulmonar no se observan defectos de llene que sugieran tromboembolismo. El tronco de la arteria pulmonar mide 25 mm. Corazón de tamaño normal. La relación del ventrículo derecho-ventrículo izquierdo es menor de 1. Aorta torácica de trayecto y calibre conservado. Linfonodos hiliares y mediastínicos de tamaño normal. Tráquea y bronquios permeables. Parénquima pulmonar de estructura conservada, sin focos de condensación ni nódulos sospechosos. No se observa derrame pleural.

Impresión:
Examen sin hallazgos sugerentes de tromboembolismo pulmonar.